INFORME DE TC DE TÓRAX

HALLAZGOS:
Artefacto de movimiento, que limita la evaluación del examen. En este estudio no dirigido, se logra una adecuada opacificación de la arteria pulmonar y sus ramas, identificándose defecto de llene completo en la bifurcación de la arteria pulmonar derecha, con extensión a la arteria lobar superior y a la interlobar, asimismo se identifica un defecto de llene completo en la arteria lobar inferior izquierda, con extensión a todos sus ramas segmentarias y en rama subsegmentaria anterior del lóbulo superior izquierdo, todos compatibles con trombo agudo. El tronco de la arteria pulmonar mide 22 mm de diámetro. Cámaras cardíacas de tamaño conservado, con relación VD/VI <1. Árbol traqueo-bronquial principal permeable. Tenue vidrio esmerilado difuso, que impresiona estar en contexto de hipoinsuflación. Engrosamiento septal liso, de predominio apical y en regiones posteriores, asociado a vidrio esmerilado en porciones declives. No se identifican focos de condensación. Mínimo derrame pleural derecho. Pericardio sin alteraciones. Grandes vasos mediastínicos de trayecto y calibre normales. Catéter venoso yugular izquierdo, con extremo distal en vena cava superior. No se observan linfonodos mediastínicos aumentados de tamaño. Esófago levemente engrosada forma difusa, de aspecto edematoso. Estructura ósea torácica sin lesiones de aspecto agresivo. Evaluación limitada de lesiones traumáticas, dado múltiples artefactos de doble contorno por movimiento. Extenso enfisema de las partes blandas asociado a cambios inflamatorios del tejido celular subcutáneo y planos musculares centrados en la torácica media y baja, con extensión cefálica hacia el musculo deltoides y caudalmente hacia la pared abdominal, con incipiente colección en el músculo dorsal ancho, según lo descrito en estudio de abdomen y pelvis.

IMPRESIÓN:
Tromboembolismo pulmonar agudo bilateral de ramas principales sin signos de sobrecarga ventricular derecha. Extenso enfisema de la pared toracoabdominal derecha, asociado a cambios inflamatorios e incipiente colección en el músculo dorsal ancho. Mínimo derrame pleural derecho. Signos sugerentes de leve congestión pulmonar. Engrosamiento esofágico difuso, de aspecto edematoso.